TC de tórax
Hallazgos: Examen técnicamente adecuado, con buena opacificación de la arteria pulmonar. No se observan defectos del llene en el árbol arterial pulmonar compatibles con trombos. El tronco de la arteria pulmonar mide 22 mm. Cámaras cardiacas de tamaño conservado, con relación ventricular conservada. Grandes vasos mediastínicos permeables, de calibres y trayectos conservados. Leve ateromatosis cálcica aórtica. Adenopatía paratraqueal inferior derecha e hiliares bilaterales de hasta 11 mm. Derrame pleural laminar izquierdo. Significativo aumento de la extensión y densidad de los focos neumónicos bilaterales de predominio periférico, actualmente corresponden en su mayoría a condensaciones que determinan leve retracción de las cisuras y dilataciones bronquiales, algunas de morfología perilobulillar. Persisten pequeñas lesiones quísticas aéreas interpuestas. No se observan lesiones óseas destructivas. Disminución de la densidad hepática.
Impresión: Sin evidencia de tromboembolismo pulmonar. Progresión de la neumonía viral multifocal con signos sugerentes de organización. Adenopatías hiliares y mediastínica de aspecto reactivo. Esteatosis hepática. Resto sin cambios significativos que consignar.